Hallazgos:
Árbol tráqueo-bronquial principal permeable. Grandes vasos mediastínicos de trayecto y calibre normal. Se observa engrosamiento liso de los septos interlobulillares en forma bilateral y difusa, asociado a engrosamiento peribronquial. Nódulos centrolobulillares de distribución al azar, en forma difusa, de hasta 8 mm. Bandas atelectásicas subsegmentarias bibasales. Leve derrame pleural bilateral. No se observa neumotórax. No se observa linfonodos mediastínicos aumentados de tamaño, sin embargo, en numero algo mayor a lo habitual. Algunos en hilio derecho calcificados, de aspecto secuelar a tbc. Corazón de tamaño normal. Vía venosa yugular derecha, con extremo en vena cava superior.

Impresión:
Signos de edema intersticial. Pequeños nodulos pulmonares con densidad en vidrio esmerilado, de predominio en apices. Parece manifestación del edema alveolar. Bandas atelectásicas subsegmentarias bibasales. Leve derrame pleural bilateral.